Informe de TC de tórax

Antecedentes:
Disnea, flutter + RVR, DD elevado, sospecha de tromboembolismo pulmonar.

Descripción de hallazgos:
Adecuado contraste de la arteria pulmonar y sus ramas, sin identificarse defectos de llene sugerentes de trombos. El tronco arterial pulmonar mide 30 mm. Aorta torácica permeable y de calibre conservado. Corazón con aumento de tamaño de las aurículas, no se observa derrame pericárdico. Linfonodos mediastínicos paratraqueales inferiores derechos, subcarinales, subaórticos e hiliares bilaterales levemente aumentados de tamaño hasta 13 mm. Derrame pleural bilateral moderado, mayor a derecha. Vía aérea principal permeable. No se observa focos de condensación. Atelectasia parcial de los lóbulos inferiores. Engrosamiento septal liso y del intersticio axial pulmonar bilateral, asociado a tenues imágenes en vidrio esmerilado perihiliares. No se observa nódulos de carácter sospechoso. Esqueleto torácico sin lesiones traumáticas o destructivas. Líquido laminar en gotiera parietocólica izquierda, perihepático y leve aumento de densidad del tejido adiposo perivesicular.

Impresión diagnóstica:
Sin evidencia tromboembolismo pulmonar. Hallazgos compatibles con edema pulmonar. Derrame pleural bilateral. Dilatación biauricular. Adenopatías hiliares y mediastínicas.